Descripción de hallazgos:
Árbol traqueo bronquial principal permeable. No se observa imágenes de condensación. Los nódulos pulmonares del segmento superior del lóbulo inferior derecho (Imagen 151 y 146), del segmento basal anteromedial del lóbulo inferior izquierdo (imagen 197) y el nódulo sólido poligonal paracisural derecho (imagen 139), sin cambios con respecto al estudio previo. No se observan nuevos nódulos pulmonares. Superficie pleural y pericardio sin alteraciones. Corazón de tamaño normal. Grandes vasos mediastínicos de calibre y trayecto conservado. Tronco arteria pulmonar mide 21 mm. No se observa adenopatías mediastínicas. Esqueleto torácico sin lesiones traumáticas ni destructivas evidentes.

Impresión diagnóstica:
Nódulos pulmonares indeterminados, sin cambios con respecto a estudio previo.